TC DE TÓRAX

HALLAZGOS:
Árbol traqueobronqueal principal permeable. No se identifican focos de condensación, pequeños nódulos menores a 2 mm paracisurales y subpleurales en el segmento posterior del lóbulo superior derecho y otra en segmento basal posterior derecha y basal lateral izquierda (imagen 182, 268 y 286 respectivamente) además se identifican un nódulo parenquimatoso de similar tamaño en el segmento basal anterior del lóbulo inferior izquierdo (imagen 240). Algunos otros nódulos calcificados de aspecto benigno. No se identifica derrame pleural ni pericárdico. Corazón de tamaño normal. Grandes vasos mediastínicos sin alteraciones, catéter con reservorio pectoral derecho con extremo distal en vena cava superior. No se identifican adenopatías mediastínicas ni hiliares. No se identifican lesiones traumáticas ni destructivas en el esqueleto torácico. Pequeña hernia diafragmática posterior derecha, de contenido graso.

IMPRESIÓN:
Pequeños nódulos inespecífico, con mayor probabilidad un hallazgo benigno.